Hallazgos:
Vía aérea principal permeable. Nódulos pulmonares en el segmento basal lateral derecho de 8 mm (imagen 235, previo 8 mm), en el segmento apical del LSD de 4 mm (Img 28) sin cambios y de 3 mm (imagen 230, previo 4 mm), este último de leve menor tamaño con respecto a estudio anterior. Persisten sin cambios las opacidades pleuroparenquimatosas en lóbulos superiores. No se observa focos de condensación ni aparición de nuevos nódulos. No se observa derrame pleural. Corazón de tamaño normal. Pericardio sin alteraciones. Grandes vasos mediastínicos de calibre y trayecto conservado. Reservorio de quimioterapia en región pectoral izquierda, con extremo distal de catéter en vena cava superior. No se observa linfonodos mediastínicos mayores a 10 mm de diámetro menor. Foco de enostosis en el aspecto posterior del 5° arco costal izquierdo, sin cambios. No se observa lesiones óseas infiltrativas.

Impresión:
Sa